Tomografía computada de tórax
Hallazgos: Árbol traqueo-bronquial principal permeable. Pulmones adecuadamente insuflados, sin imágenes de condensación. Nódulo pulmonar sólido menor a 2 mm en el segmento superior del lóbulo inferior derecho (imagen 137). Nódulo poligonal de 4 mm en segmento anterior del lóbulo superior derecho, con aspecto de linfonodo. No se observa derrame pleural. Corazón de tamaño normal. No se observa derrame pericárdico. Ateromatosis de arterias coronarias. Grandes vasos mediastínicos de trayecto y calibre normales. Ateromatosis aórtica. No se observan linfonodos mediastínicos aumentados de tamaño. Esqueleto torácico sin lesiones traumáticas ni infiltrativas evidentes.
Impresión: Pequeño nódulo pulmonar derecho, de naturaleza indeterminada. Ateromatosis aórtica y de arterias coronarias.